TOMOGRAFÍA COMPUTADA DE TÓRAX
HALLAZGOS: Tráquea y bronquios permeables. Cicatriz en el segmento apicoposterior del lóbulo superior, con bronquiectasias asociadas a este nivel. Enfisema pulmonar centrolobulillar tenue. Nódulo pulmonar calcificado en el lóbulo inferior derecho, asociado a ganglios hiliares y mediastínicos calcificados. En el segmento apical del lóbulo superior derecho se observa un nódulo benigno de 5 mm con calcificación central. En el segmento anterior del lóbulo superior derecho se observan focos de ocupación del espacio aéreo de morfología irregular, con distribución peribroncovascular y periférica, con broncograma aéreo, sin evidencias de cavitación y con algunos nódulos pequeños adyacentes. Similar hallazgo se observa en el lóbulo medio, con focos de relleno alveolar de distribución preferentemente peribronquial y en el lóbulo inferior derecho nódulos peribronquiales menores de 10 mm. Leve disminución de volumen del lóbulo inferior derecho. No se observa derrame pleural. Grandes vasos del mediastino de trayecto y calibre conservados. Placas de calcio en la pared aórtica y arterias coronarias. Corazón de tamaño normal. Pericardio sin alteraciones. No se observan adenopatías mediastínicas. Ensanchamiento del hiato esofágico con paso del estómago hacia el tórax, adyacente a la pared del esófago. Engrosamiento de la pared esofágica de hasta 6 mm, con disminución de calibre de su lumen. No se observan adenopatías a este nivel.
IMPRESIÓN: Gran hernia paraesofágica. Engrosamiento y estenosis del lumen del esófago distal. Estigmas de tuberculosis previa. Focos de relleno alveolar. Nódulos en el pulmón derecho, de predominio en el lóbulo superior y medio, que pueden corresponder a un compromiso infeccioso, entre los cuales cabe mencionar una reactivación de tuberculosis. Enfisema pulmonar. Arterio-esclerosis aórtica y coronaria.